Descripción de hallazgos: Tráquea y bronquios permeables y de calibre normal. El foco de consolidación del segmento anterior del lóbulo superior derecho ha desaparecido, y se ve representada por una banda parenquimatosa retractil y algunas bronquiectasias del parénquima adyacente. También ha disminuido en tamaño y densidad la banda parenquimatosa lineal ubicada en relación a los bronquios de los segmentos superior y posteriores del lóbulo inferior izquierdo, mide 3 mm. de grosor máximo. Nódulo de 4 mm. en el segmento ápico posterior del lóbulo superior izquierdo, sin cambios. Grandes vasos mediastínicos de configuración y calibre conservado. Placas de ateroma calcificadas en aorta y arterias coronarias. Corazón de tamaño normal. Linfonodos mediastínicos de tamaño normal.
Impresión diagnóstica: Desaparición de focos de condensación del LSD y LII. Secuelas parenquimatosas retractiles en los segmentos comprometidos. Arterioesclerosis aórtica y coronaria.